Informe de TC de tórax
Hallazgos: Se realiza adquisición helicoidal desde los ápices hasta las bases pulmonares, posterior a la administración de medio de contraste. Se logra adecuada opacificación de arterias pulmonares hasta el nivel subsegmentario. Se identifica un defecto de llene oclusivo a nivel de la arteria para el segmento anterior del lóbulo superior derecho. Dudoso defecto de llene a nivel lingular a izquierda. Relación VD - VI es menor a 1. El tronco de la arteria de pulmonar es de calibre normal (27 mm). Corazón de tamaño normal. No se identifica derrame pericárdico. Aorta y ramas supra aórticas principales permeables, de calibre normal. No se identifican adenopatías mediastínicas. En el parénquima pulmonar se identifican atelectasias bibasales. Leve derrame pleural derecho. No se observan signos de neumotórax. Colección hidroaérea subfrénica derecha, descrita en estudio dirigido. Leve cantidad de aire en el espesor del tejido celular subcutáneo en la región infra clavicular derecha y a nivel intra raquídeo.
Impresión diagnóstica: Signos de tromboembolismo pulmonar agudo de nivel subsegmentario bilateral, sin signos de sobrecarga ventricular derecha. Atelectasias bibasales. Leve derrame pleural derecho. Enfisema subcutáneo en región infra clavicular derecha y aire intra raquídeo, probablemente post procedimiento. Colección subfrénica derecha descrita en estudio dirigido.